TC de tórax
Hallazgos: Se logra adecuado contraste a nivel de arteria pulmonar y ramas segmentarias. No se observan defectos de llene sugerentes de trombos. Tronco de la arteria pulmonar de calibre normal, mide 28 mm. Corazón aumentado de tamaño, sin desviación de septo y con relación VD/VI menor a 1. Calcificaciones gruesas en el plano valvular aórtico. Leve derrame pericárdico. Grandes vasos mediastínicos de trayecto y calibre normal. Se observa reflujo del medio de contraste a venas suprahepáticas y azigos. Árbol tráqueo-bronquial principal permeable. Condensación en el segmento lateral del lóbulo medio y opacidades en vidrio esmerilado basal derecha. Leve engrosamiento de septos a nivel bibasal. Moderado derrame pleural derecho. No se observa adenopatías mediastínicas. Leve cantidad de líquido peri hepático.
Impresión diagnóstica: Examen negativo para tromboembolismo pulmonar. Condensación en lóbulo medio y opacidades en vidrio esmerilado basal derecha de probable etiología inflamatoria-infecciosa. Moderado derrame pleural derecho. Leve derrame pericárdico. Signos congestivos pulmonares leve. Calcificaciones gruesas en el plano valvular aórtico.